TC DE TÓRAX

HALLAZGOS:
Se obtuvo una adecuada representación del territorio de arteria pulmonar con inyección de contraste endovenoso. El tronco de la arteria pulmonar es de calibre normal, alcanza 2.3 cm. Se observa ramas intrapulmonares permeables hasta el nivel subsegmentario. En el parénquima pulmonar no se encontró áreas de condensación, pequeña opacidad lineal del segmento medial del lóbulo medio posiblemente cicatricial. Corazón de tamaño normal relación VD - VI menor a 1. No observo derrame pericárdico. No se observa adenopatías mediastínicas.

IMPRESIÓN DIAGNÓSTICA:
Examen sin evidencias de trombo embolismo pulmonar actual.